Tomografía computada de tórax

Descripción de hallazgos:
Vía aérea principal permeable. No se observa imágenes de condensación. Numerosos nódulos pulmonares bilaterales de distribución predominante periférica y de márgenes mal definidos, algunos de los cuales se observan cavitados o con centro radiolúcido. Los de mayor tamaño miden hasta 13 mm y se ubican en los segmentos posterior del LSD y anterior del LSI y en el segmento superior del LID. Derrame pleural bilateral laminar. Corazón de tamaño normal. Calcificaciones en vasos coronarios. No se observa derrame pericárdico. Grandes vasos mediastínicos de calibre normal. Ateromatosis aórtica y de vasos supraaórticos. Menor calibre las venas braquiocefálica, yugular y subclavia derechas, con desarrollo de algunas colaterales. Se asocia aumento de grosor y densidad de las partes blandas de la pared torácica ipsilateral. Adenopatías axilares derechas de hasta 11 mm. Adenopatías mediastínicas paratraqueales derechas de hasta 11 mm. Esqueleto torácico sin lesiones infiltrativas. Fracturas antiguas de arcos costales bilaterales. Pequeña hernia hiatal.

Impresión:
Nódulos pulmonares bilaterales periféricos, algunos cavitados, que dado sus características y antecedentes pueden tener un origen embólico séptico. Derrame pleural laminar bilateral. Signos de trombosis crónica de venas braquiocefálica, yugular y subclavia derechas. Cambios inflamatorios de la pared torácica ipsilateral. Adenopatías mediastínicas, posiblemente reactivas. Ateromatosis aortocoronaria y de vasos supraaórticos. Hernia hiatal.